INFORME DE TC DE TÓRAX
HALLAZGOS: Se logra adecuado contraste a nivel de arteria pulmonar y ramas segmentarias. No se observan defectos de llene sugerentes de trombos. Arteria pulmonar a nivel de la bifurcación de calibre normal. Aumento del tamaño cardiaco, sin desviación de septo y con relación VD/VI menor a 1. Derrame pericárdico de leve cuantía. Calcificaciones en el plano valvular aórtico Grandes vasos mediastínicos de trayecto y calibre normal. Placas de ateroma aórticas y en troncos arteriales supraaórticos, con algunas calcificaciones. Derrame pleural bilateral de leve cuantía, con densidad líquida. Esófago con contenido líquido. Árbol tráqueo-bronquial principal permeable. Tráquea con deformidad en vaina de sable. Engrosamiento de las paredes bronquiales. Enfisema paraseptal y centrolobulillar con predominio en lóbulos superiores. Densidades en vidrio esmerilado de predominio basal derecho. Densidades lineales irregulares periféricas en el segmento singular. Atelectasias y condensación en segmentos basales posteriores en el lóbulo inferior izquierdo. Placas pleurales parcialmente calcificadas en el aspecto anterior y posterior del hemitórax derecho. Derrame pleural izquierdo de leve cuantía. Linfonodo de la venta aorto pulmonar prominente, sin variaciones. Marcapasos torácico izquierdo, con electrodos continuos con extremo ventrículo derecho, en el tracto de salida. Imágenes focales escleróticas de 4 mm en el cuerpo vertebral de T7 y de 7 mm en el cuerpo vertebral de T 11 sin cambios. Aumento de tamaño de la glándula tiroides a expensas del lóbulo derecho.
IMPRESIÓN: Examen negativo para tromboembolismo pulmonar. Engrosamiento pleural y calcificaciones derechas de aspecto secuelar. Patrón en vidrio esmerilado mayor a derecha que puede estar en contexto de un edema pulmonar asimétrico. No se puede descartar un compromiso inflamatorio-infeccioso. Enfisema moderado. Atelectasia parcial y condensación en el lóbulo inferior izquierdo. Derrame pleural izquierdo de leve cuantía. Cardiomegalia. Derrame pericárdico de leve cuantía. Ateromatosis aórtica y de troncos arteriales supraaórticos. Adenopatía mediastínica. Bocio.